TOMOGRAFÍA COMPUTADA DE TÓRAX

DESCRIPCIÓN DE HALLAZGOS:
En el territorio vascular pulmonar no se observan defectos de llene que sugieran tromboembolismo. El tronco de la arteria pulmonar principal mide 30 mm. Corazón de tamaño normal con relación ventrículo derecho - ventrículo izquierdo menor de 1. Leve cantidad de líquido pericárdico. Derrame pleural bilateral simétrico. Condensación atelectásica en ambos lóbulos inferiores. Linfonodos hiliares y mediastínicos normales.

IMPRESIÓN:
Examen negativo para tromboembolismo pulmonar. Derrame pleural bilateral asociado a condensación atelectásica en los lóbulos inferiores.